Descripción de hallazgos:
Árbol traqueobronquial principal permeable. Pulmones adecuadamente insuflados. No se observan imágenes de condensación ni nódulos mayores de 3 mm. Superficies pleurales y pericardio sin alteraciones. Corazón de configuración y tamaño normal. Grandes vasos mediastínicos de trayecto y calibre habituales. No se observa linfonodos mediastínicos mayores de 10 mm. No se identifica lesiones óseas traumáticas ni destructivas. Espondilosis dorsal leve. Reservorio quimioterapia en región pectoral izquierda, con catéter venoso que muestra un recorrido parcialmente extravascular en su segmento medio y cuyo extremo distal se insinúa en el tronco braquiocefálico (en control previo con recorrido completamente intravascular y su extremo distal se situaba en vena cava superior).

Impresión:
Examen sin evidencia de diseminación torácica de primario conocido. Catéter de quimioterapia con recorrido anómalo.